TOMOGRAFÍA COMPUTADA DE TÓRAX

HALLAZGOS:
Árbol traqueo bronquial principal permeable. Leve engrosamiento de las paredes bronquiales. No se observa imágenes de condensación. Los nódulos descritos en el examen previo no presentan cambios. El mayor de ellos mide 8 mm y se encuentra ubicado en el segmento basal lateral del lóbulo inferior derecho (imagen 233, serie 1). Pequeño nódulo calcificado basal posterior izquierdo, sin cambios. Menor densidad del parénquima del lóbulo inferior izquierdo, con menor número de estructuras vasculares, lo que puede sugerir algún grado de bronquiolitis constrictiva. Superficies pleurales y pericardio sin alteraciones. Corazón de tamaño conservado. Grandes vasos mediastínicos de trayecto y calibre conservados. No se observa linfonodos mediastinicos o hiliares aumentados de tamaño. Esqueleto torácico sin lesiones traumáticas ni infiltrativas evidentes. Espondilosis dorsal. Reservorio de quimioterapia proyectado en la región supraclavicular derecha, con catéter con extremo distal en aurícula derecha.

IMPRESIÓN:
Nódulos pulmonares bilaterales sin cambios.